Tomografía computada de tórax

Hallazgos:
Árbol traqueo-bronquial principal permeable. Pequeño traqueocele posterolateral derecho. Pulmones adecuadamente insuflados, sin imágenes de condensación ni nódulos. Superficies pleurales y pericardio sin alteraciones. Corazón de tamaño normal. Grandes vasos mediastínicos de calibre y trayecto conservados. No se observan linfonodos mediastínicos aumentados de tamaño. Esqueleto torácico sin lesiones. Pequeña imagen sugerente de quiste tiroideo en lóbulo izquierdo.

Impresión:
Sin evidencia de diseminación de primario conocido.